Hallazgos: Árbol traqueo-bronquial principal permeable. Algunas impactaciones mucosas bronquiales basales derechas. Bandas atelectásicas y atelectasia subpleural basal posterior bilateral. No se observan focos de condensación ni nódulos sospechosos. Superficies pleurales normales sin engrosamientos o derrame. Corazón de tamaño normal. Calcificación de la válvula aortica y anillo mitral. Leve cantidad de líquido pericárdico. Tronco de la pulmonar de calibre conservado. Aterosclerosis aórtica. Como variante anatómica se identifica origen de la arteria carótida común izquierda del tronco braquiocefálico. No se observa linfonodos mediastínicos aumentados de tamaño. Leve acuñamiento vertebral de T3. No se observan lesiones óseas destructivas o infiltrativas. Nódulo tiroideo derecho de 11 mm. Sonda enteral con extremo distal en fondo gástrico.
Impresión: Atelectasias basales bilaterales. Ateromatosis calcificada aórtica. Nódulo tiroideo derecho.